Hallazgos:
Tráquea y bronquios principales permeables. Pequeño traqueocele posterolateral derecho. No se observa imágenes de condensación ni nódulos mayores a 5 mm. Superficies pleurales sin alteraciones. Corazón de tamaño normal. No se observa derrame pericárdico. Grandes vasos mediastínicos de trayecto y calibre conservados. No se observa linfonodos mediastínicos mayores a 10 mm. Esqueleto torácico sin lesiones traumáticas ni infiltrativas. Numerosos linfonodos axilares bilaterales, algunos discretamente aumentados de tamaño.

Impresión:
Sin hallazgos patológicos significativos en pulmones y vía aérea. Discreto aumento de tamaño de linfonodos axilares bilaterales